Informe de TC de tórax
Descripción de hallazgos: Se tiene a la vista Tomografía Computada de junio del 2011 para comparar Árbol tráqueo-bronquial principal permeable. Grandes vasos mediastínicos de trayecto y calibre normal. Enfisema pulmonar centro lobulillar y paraseptal. Aparición de nódulo de 4 mm en el segmento anterior del lóbulo superior derecho Resto de los nódulos pulmonares sin variaciones significativas. Grandes vasos de configuración y calibre conservado. No se observa derrame pleural. No se observa linfonodos mediastínicos aumentados de tamaño. Corazón de tamaño normal. Nódulo de de partes blandas de la pared torácica derecha sin variaciones
Impresión: Nodulo pulmonar de aparición reciente en el lóbulo superior derecho. Estabilidad de los restantes nódulos pulmonares.